Tomografía computada de tórax

Descripción de hallazgos:
Árbol tráqueo-bronquial principal permeable. Engrosamiento bronquial. Divertículo traqueal posterolateral derecho. Moderado enfisema centrolobulillar y paraseptal, de predominio en lóbulos superiores. Opacidades en vidrio esmerilado y reticulares en segmento posterior del LSD en los lóbulos inferiores, de distribución periférica, mayores a derecha, asociadas a algunos septos engrosados, sin dilatación bronquial significativa ni panalización, que persisten en adquisición en prono. Pequeño nódulo de 4 mm en el LSD (imagen 185). No se observan nódulos sospechosos. Pleura sin alteraciones. Corazón de tamaño normal. Pericardio sin alteraciones. Grandes vasos mediastínicos de trayecto y calibre normal. Calcificaciones de aorta descendente, coronarias y vasos supraaórticos. No se observa linfonodos mediastínicos aumentados de tamaño. Fractura de novena y décima costilla derechas.

Impresión:
Moderado enfisema pulmonar asociadoas a signos de enfermedad pulmonar intersticial leve. Ateromatosis de aorta, coronarias y vasos supraaórticos. Fracturas costales derechas.